HALLAZGOS:
Árbol traqueo-bronquial principal permeable. Existe una amplia comunicación entre el bronquio del LM y una lesión cavitada de gran tamaño del mismo lóbulo. Esta cavidad presenta áreas discontinuas de pleura visceral que comunican con la coleccion pleural adyacente. Extensas áreas de condensación con atelectasia en segmento posterior del LSD, completa del LID, basal posterior y lateral del LII, y segmento apicoposterior del LSI, marginadas por vidrio esmerilado. Colección hidroaérea pleural derecha, de contornos redondeados y con tabiques, con mayor densidad (47 UH) hacia segmentos dependientes. Tubo pleural ingresando por 6º espacio intercostal derecho, contactando parénquima pulmonar y con extremo distal en receso pleuro-mediastínico medial - apical, al nivel de la arteria subclavia derecha, sin relación con la colección pleural ipsilateral. Leve derrame pleural basal izquierdo. La lesiones focales a nivel del segmento anterior del LSI y segmento lingular inferior, impresionan mejor definidas y de leve menor tamaño que en examen previo. Ascenso del hemidiafragma derecho. Corazón de tamaño normal. No se observa derrame pericárdico. Grandes vasos mediastínicos de trayecto y calibre normales. Calcificaciones parietales a nivel del arco aórtico y troncos supraorticos. Linfonodos mediastínicos de hasta 8 mm paratraqueales derechos y subaórticos. Cambios degenerativos multisegmentarios en columna dorsal.

IMPRESIÓN:
Lesión cavitada del LM, comunicada ampliamente a bronquio lobar, y aparentemente a colección pleural. Colección pleural hidroaérea derecha de aspecto organizado y con componente hematico. Extensos focos de condensación bilaterales, de predominio en lóbulos inferiores y mayor a derecha. Lesiones focales en LSI y língula, de menor tamaño que en examen previo. Tubo pleural derecho sin relación a la colección pleural derecha. Leve derrame pleural izquierdo. Ateromatosis cálcica de la aorta.